Informe de TC de tórax
Hallazgos: Árbol tráqueo bronquial principal permeable. No se observa imágenes de condensación. Nódulos pulmonares de 3 y 4 mm en el segmento superior del lóbulo inferior derecho (Imagen 193) y de 3 mm en segmento basal anteromedial del lóbulo inferior izquierdo (imagen 258), sin cambios. Nódulo solido poligonal adosado paracisural derecho (imagen 188), sin cambios. No han aparecido nuevos nódulos pulmonares. Superficies pleural y pericardio sin alteraciones. Corazón de tamaño normal. Grandes vasos mediastínicos de calibre y trayecto conservado. No se observa adenopatías mediastínicas. Esqueleto torácico sin lesiones traumáticas ni destructivas evidentes.
Impresión diagnóstica: Control de nódulos pulmonares, de naturaleza indeterminada, sin cambios.